Informe de TC de tórax

Hallazgos:
Adecuada opacificación de la arteria pulmonar y sus ramas, sin observarse defectos de llene sugerentes de trombos. El tronco de la arteria pulmonar de calibre normal mide 2, 3 cm. Aorta torácica de trayecto y calibre normal. Corazón de tamaño normal. Relación VD/VI menor a 1. No se observa linfonodos mediastínicos aumentados de tamaño. Árbol tráqueo-bronquial principal permeable. Pulmones bien insuflados, sin sombras de condensación ni nódulos. No se observa derrame pleural ni pericardico.

Impresión:
Examen negative para TEP.